INFORME DE TC DE TÓRAX
HALLAZGOS: Examen técnicamente adecuado, con buena opacificación de la arteria pulmonar y sus ramas. No se observan defectos de llene en el árbol arterial pulmonar compatibles con trombos. Imagen hipodensa endoluminal en la arteria subsegmentaria en el segmento anterior de lóbulo superior derecho, no dilatada, probablemente artefactual por endurecimiento de haz. Tronco de la arteria pulmonar de 25 mm de diámetro. Cámaras cardiacas de tamaño conservado, con relación VD/VI menor a 1. Pericardio sin alteraciones. Grandes vasos mediastínicos conservados. Pequeña placa de ateroma calcificada en la aorta descendente. No se observan linfonodos mediastínicos ni axilares aumentados de tamaño. No se observa derrame pleural. Árbol traqueo-bronquial principal permeable. Focos de vidrio esmerilado de predominio periférico que afectan todos los lóbulos pulmonares, predominando en lóbulo inferior derecho asociados a zonas de engrosamiento intersticial que determina patrón en empedrado, sin cambios respecto a estudio previo. En esqueleto torácico no se observan lesiones óseas destructivas. Bazo discretamente aumentado de tamño, mide 145 mm de diámetro céfalo caudal.
IMPRESIÓN: Examen sin evidencias de tromboembolismo pulmonar. Neumonía multifocal sin cambios respecto a estudio previo. Esplenomegalia.